Antecedentes clínicos de neumotórax espontáneo, 3er episodio. Hallazgos. Tráquea y bronquios de calibre normal. Tubo pleurostomía anterior y superior derecho. Leve neumotórax derecho. Atelectasias segmentarias posterior del lóbulo superior derecho, superior, basal posterior y basal medial del lóbulo inferior ipsilateral. Obliteración de dichos bronquios segmentarios, probablemente determinado por tapones mucosos. No se identifican áreas de condensación ni lesiones nodulares pulmonares. No se observan bulas ni blebs de gran tamaño. Mosaico de perfusión pulmonar izquierdo. No hay evidencias de derrame pleural. Corazón de tamaño normal. Arteria pulmonar de 28 mm. Aorta de calibre y trayecto normales. Tronco vasculares supraaórticos de calibres normales. No se identifican adenopatías mediastino. No hay evidencia de lesiones óseas. Leve enfisema de las partes blandas del tórax derecho.
Impresión: Leve neumotórax derecho con tubo de pleurostomía en buena ubicación. Atelectasias segmentarias en lóbulos superior e inferior del pulmón derecho asociado a obstrucción bronquial. Signos de enfermedad de la vía aérea pequeña.